TC DE TÓRAX

HALLAZGOS:
Se logra adecuado contraste a nivel de arteria pulmonar y ramas segmentarias. Defectos de llene en ramas subsegmentarias arteriales pulmonares bilaterales, en lóbulo superior derecho y ambos lóbulos inferiores. Arteria pulmonar a nivel de la bifurcación de calibre normal. Cámaras cardiacas de tamaño normal, sin desviación de septo y con relación VD/VI menor a 1. Árbol tráqueo-bronquial principal permeable. Grandes vasos mediastínicos de trayecto y calibre normal. No se observan focos de condensación. No hay derrame pleural. Linfonodos mediastínicos de tamaño normal.

IMPRESIÓN DIAGNÓSTICA:
Tromboembolismo pulmonar bilateral sin signos de sobrecarga ventricular.